Hallazgos: Árbol traqueo-bronquial principal permeable. Leve dilatación bronquial central bilateral. No se observa focos de condensación. Nódulo subpleural de 5 mm en el segmento lateral del lóbulo medio (imagen 192), sin cambios, de aspecto no agresivo. Nódulo calcificado de 3 mm en la língula, benigno. Superficies pleurales y pericardio sin alteraciones. Corazón de tamaño normal. Calcificaciones coronarias. Grandes vasos mediastínicos de calibre normal, permeables. No se observa linfonodos mediastínicos aumentados de tamaño. Esqueleto torácico sin lesiones traumáticas ni destructivas.
Impresión diagnóstica: Examen sin signos de diseminación intratorácica. Ateromatosis coronaria.